TC de tórax
Hallazgos: Tráquea y bronquios de calibre normal, permeables. Nódulos de 4 mm en el segmento superior del lóbulo inferior derecho (img 191), de 2 mm en el segmento basal lateral del lóbulo inferior derecho (293) y de 6 mm en el segmento apical de lóbulo superior derecho (imagen 43), que no ha variado respecto del control previo. Pequeño nódulo subpleural de 3 mm que corresponde a linfonodo en lóbulo superior derecho. No se han agregado lesiones nodulares pulmonares ni áreas de condensación. No hay evidencia derrame pleural. Corazón de tamaño normal. Arteria pulmonar de calibre normal. Aorta de calibre y trayecto normales. No se identifica adenopatías mediastínicas ni axilares. No se identifica lesiones óseas destructivas.
Impresión: Pequeños nódulos pulmonares derechos, de naturaleza indeterminada, estables.